Descripción de hallazgos:
Árbol traqueo-bronquial principal permeable. No se observan imágenes de condensación. Se observan dos nódulos sólidos de 9 mm en el segmento anterior del LSD (imagen 139), de 5 mm en el segmento superior del lóbulo inferior derecho (imagen 177), de similar tamaño a estudio previo. Nódulos calcificados en la cisura mayor izquierda de 22mm (imagen 89), en el segmento lingular de 28 mm (imagen 175) y otro más pequeño subpleural del segmento basal lateral del lóbulo inferior izquierdo de 5mm (imagen 179), de similar tamaño respecto a estudio previo. No se observa derrame pleural ni pericárdico. Corazón de tamaño normal. Grandes vasos mediastínicos de trayecto y calibre normales. No se observa adenopatías mediastínicas. Reservorio de quimioterapia en la región pectoral derecha con extremo distal en vena cava superior. Gran hernia hiatal, asociada a dilatación esofágica sin cambios. Esqueleto torácico con espondilosis multisegmentaria y osteocondrosis, sin lesiones infiltrativas.

Impresión:
Nódulos pulmonares bilaterales, sin cambios respecto a estudio previo. Gran hernia hiatal, sin cambios.